TC DE TÓRAX

HALLAZGOS:
Tráquea y bronquios de calibre normal, permeables. Defecto a nivel del hiato esofágico con diámetros máximos de aproximadamente 5,3 x 3 cm. Se observa un gran saco herniario con ascenso el tórax de la gastro-yeyuno anastomosis, de asas de yeyuno proximal y parte del colon transverso, determinando ocupación del hemitórax inferior izquierdo y atelectasias de los segmentos basales del lóbulo inferior izquierdo y de la língula. Se asocia engrosamiento parietal y leve dilatación de algunas asas, edema del mesenterio y leve cantidad de líquido interasas. No se identifican colecciones adyacentes ni signos de perforación evidentes. No se observan focos de condensación ni nódulos pulmonares sospechosos. Leve derrame pleural izquierdo laminar. A derecha no se observa derrame pleural. Pericardio fino. Corazón de tamaño normal, levemente desplazado hacia anterior por contenido herniario. Grandes vasos mediastínicos de calibre y trayecto conservados. No se identifican linfonodos mediastínicos aumentados de tamaño. No se observan lesiones óseos infiltrativas ni destructivas evidentes en el esqueleto torácico.

IMPRESIÓN:
Hernia hiatal, con ascenso al hemitórax izquierdo de asas de yeyuno y parte del colon, con signos sugerentes de sufrimiento de asas. Leve derrame pleural izquierdo.